TC de tórax
Hallazgos: Tráquea y bronquios principales, sin alteraciones. Pulmones bien insuflados, sin imágenes de condensación ni nódulos sospechosos. Banda atelectásica basal inferior izquierda. Enfisema pulmonar aislado, leve. No se observa derrame pleural. Grandes vasos mediastínicos de calibre y trayecto conservado. Ateromatosis difusa de la aorta intratorácica, con placas blandas en aorta y cayado Corazón de tamaño normal. No se observa linfonodos mediastínicos aumentados de tamaño. Esqueleto torácico sin lesiones infiltrativas ni traumáticas. Hernia diafragmática anterior, con ascenso de leve cantidad de tejido adiposo.
Impresión: Examen sin hallazgos de significado patológico.